Informe de TC de tórax
Hallazgos: Examen técnicamente adecuado, con buena opacificación de la arteria pulmonar y sus ramas. No se observan defectos de llene en el árbol arterial pulmonar compatibles con trombos. Tronco de la arteria pulmonar de 22 mm de diámetro. Cámaras cardiacas de tamaño conservado, con relación VD/VI < 1. Grandes vasos mediastínicos sin alteraciones. No se observan linfonodos mediastínicos aumentados de tamaño. Superficies pleurales y pericardio sin alteraciones. Tubo de traqueostomía permeable, bien posicionado. Árbol traqueo-bronquial principal permeable. Neumomediastino de menor cuantía. Regresión completa de enfisema de partes blandas cervicales bajas descritas en estudio previo. Respecto a los multiples focos de condensación parcheados peribroncovasculares y periférico bilaterales y los nódulos centrolobulillares bilaterales, algunos con distribución en árbol en brote se identifican de menor cuantia respecto a estudio previo. Esqueleto torácico sin lesiones.
Impresión: Examen sin evidencias de tromboembolismo pulmonar. Neumonia multifocal y signos de bronquiolitis infecciosa bilateral de menor cuantía que estudio previo. Neumomediastino.